Hallazgos:
Arbol traqueobronquial principal permeable. Engrosamiento bronquial bilateral. Grandes vasos mediastínicos de calibre normal. Aterosclerosis aórtica y coronaria. Cambios post-revascularización. Derrame pleural moderado bilateral, mayor a izquierda. Atelectasia parcial de la língula. Aumento de atenuación en vidrio esmerilado bilateral difuso, con patrón de mosaico, sin cambios importantes en espiración. Algunos septos interlobulillares engrosados en lóbulo superior y en la base. No se observan nódulos sospechosos. Quiste de 22 mm en segmento basal medial del LID. Linfonodos mediastínicos levemente aumentados de tamaño. Corazón aumentado de tamaño en el VI, con disminución del grosor en la pared lateral e inferior, de aspecto isquémico secuelar. Calcificaciones en el plano valvular aórtico. Bazo aumentado de tamaño, mide 15 cm. Riñón izquierdo atrófico.

Impresión:
Hallazgos de edema pulmonar. Derrame pleural bilateral mayor a izquierda. Cardiomegalia. Secuelas de infarto en el VI. Esplenomegalia.